Informe de TC de tórax

Hallazgos:
Árbol traqueobronquial principal permeable. No se observan focos de condensación ni nódulos pulmonares de aspecto sospechoso. Nódulo pulmonar en sólido de 4 mm en el segmento basal anteromedial del lóbulo inferior izquierdo (imagen 159), de ubicación pericisural, compatible con un linfonodo intrapulmonar. Nódulo pulmonar sólido de 3 mm en el segmento basal anterior del lóbulo inferior derecho (imagen 197). nódulo de 3 mm basal posterior derecho (imagen 197). Atelectasia pasiva en los segmentos basales del lóbulo inferior izquierdo determinadas por ascenso diafragmático izquierdo. Pleura y pericardio sin alteraciones. Grandes vasos mediastínicos de calibre normal. El tronco arteria pulmonar mide 22 mm. Corazón de tamaño normal. No se observan linfonodos mediastínicos aumentados de tamaño. No se identifican lesiones óseas de aspecto agresivo. Algunos cambios degenerativos en columna dorsal.

Impresión diagnóstica:
Pequeño nódulo pulmonar en el lóbulo inferior derecho, de aspecto indeterminado. Ascenso diafragmático izquierdo, que determina atelectasias pasivas basales izquierdas.